Descripción de hallazgos:
Signos de lobectomía superior derecha. Árbol traqueobronquial principal permeable, con severa disminución de calibre del bronquio para el lóbulo medio, sin cambios. Extenso enfisema paraseptal y centrolobulillar, con presencia de bulas que comprometen la periferia del lóbulo inferior derecho, de hasta 59 mm, sin cambios. Nódulo sólido de bordes poco definidos adyacente a la pleura en el segmento medial del lóbulo medio, con compromiso de las estructuras bronquiolares adyacentes, con material lineal denso en su espesor, mide aproximadamente 28 mm, sin cambios significativos de tamaño. Múltiples opacidades nodulares pulmonares bilaterales, de bordes espiculados, dos de ellas de mayor tamaño que en examen previo, una en segmento superior del lóbulo inferior derecho de 7 mm (medía 4.5 mm) y otra en la língula de 6 mm (medía 4 mm). Las restantes opacidades no presentan cambios significativos de tamaño. En lóbulo inferior derecho y lóbulo medio se observan opacidades reticulares y algunas bronquiolectasias por tracción de predominio periférico, sin cambios. Prácticamente han desparecido las áreas de relleno alveolar de la periferia del lóbulo inferior izquierdo. No se observa derrame pleural. Pequeñas calcificaciones pleurales izquierdas. Reservorio derecho con catéter subclavio derecho con extremo distal en vena cava superior. Corazón de tamaño normal. Leve derrame pericárdico. Calcificaciones en arterias coronarias y plano valvular aórtico. Aorta y troncos supraaórticos con calcificaciones en su pared. Leve dilatación de aorta descendente. Linfonodos retrocrurales derechos de hasta 9 mm, sin cambios significativos. No se observa lesiones óseas destructivas. Puente óseo entre 5to y 6to arco costales izquierdos.

Impresión diagnóstica:
Nódulos pulmonares bilaterales, dos de ellos de mayor tamaño que en TC previa y los restantes sin cambios significativos de tamaño. Regresión del área de relleno alveolar del lóbulo inferior izquierdo. Adenopatías retrocrurales derechas sin cambios. Enfisema pulmonar severo, con bulas derechas asociado a signos de fibrosis pulmonar. Ateromatosis aortocoronaria y de troncos supraaórticos.